INFORME DE TC DE TÓRAX
HALLAZGOS: Árbol tráqueo-bronquial principal permeable. Engrosamiento de las paredes bronquiales y fenómenos de impactación mucosa en vía aérea periférica. Enfisema paraseptal y centrolobulillar bilateral, mayor en lóbulos superiores. No se observa imágenes de condensación. Tenues opacidades reticulares periféricas asociadas a algunas bronquiolectasias por tracción, especialmente en lóbulo medio y língula. No se observa panalización. No se observa derrame pleural ni neumotórax. Grandes vasos mediastínicos de trayecto y calibre normales, con placas de ateroma parietales aórticas y en troncos supraaórticos, de predominio hipodenso y superficie irregular. Defecto de llene en rama arteria pulmonar para el segmento anterior del lóbulo superior derecho sugerente de trombo, en este estudio no angiográfico. Leve aumento de tamaño del ventrículo derecho. No se observa derrame pericárdico. No se observa linfonodos mediastínicos aumentados de tamaño. Algunos linfonodos mediastínicos e hiliares derechos calcificados. Imagen focal hipodensa hepática de 8 mm. Nódulo hipodenso renal izquierdo de 43 mm, posiblemente quístico.
IMPRESIÓN: Enfisema pulmonar y signos de enfermedad de la vía aérea. Enfermedad pulmonar difusa leve con algunos elementos de fibrosis. Posible tromboembolismo pulmonar segmentario derecho. Leve aumento de tamaño del ventrículo derecho. Ateromatosis cálcica aórtica y de arterias coronarias.